Hallazgos:
Árbol traqueo-bronquial principal permeable. Leve engrosamiento parietal bronquial difuso. Leve enfisema pulmonar paraseptal y centrolobulillar y algunos quistes aislados pulmonares pequeños. Atelectasia parcial de lóbulos inferiores y de la língula. Derrame pleural bilateral, leve a izquierda con componente intracisural y moderado a derecha, mayor que en examen previo, sin signos de loculación. Cisura accesoria en el lóbulo superior izquierdo. Se ha resuelto el vidrio esmerilado bilateral y los signos de edema intersticial. No se observa nódulos pulmonares ni focos de condensación. Mínimo derrame pericárdico. Corazón de tamaño normal. Ateromatosis aórtica y coronaria. Grandes vasos mediastínicos de trayecto y calibre normales. No se observan linfonodos mediastínicos aumentados de tamaño. Hepatoesplenomegalia. No se identifica lesiones óseas traumáticas ni destructivas. Aumento de la densidad ósea, más notorio en los cuerpos vertebrales.

Impresión:
Derrame pleural moderado derecha y leve a izquierda, mayor que en examen previo. Mínimo derrame pericárdico. Enfisema pulmonar. Ateromatosis aortocoronaria.